Hallazgos:
Árbol traqueo-bronquial principal permeable. Pulmones adecuadamente insuflados con densidades centrolobulillares de distribución subpleural en el lóbulo inferior derecho, sin imágenes de condensación. Nódulo de 7 mm en el segmento posterior del lóbulo superior derecho (imagen 25) y un pequeño nódulo de 2 mm (imagen 36) en el segmento apicoposterior del lóbulo superior izquierdo. Nodulo solido de 4 mm en el segmento basal lateral del lóbulo inferior izquierdo (imagen 103) Superficies pleurales y pericardio sin alteraciones. Corazón de tamaño normal. Grandes vasos mediastínicos de trayecto y calibre normales. El tronco de la arteria pulmonar mide 19mm No se observan linfonodos mediastínicos aumentados de tamaño. Nódulos de schmorl en cuerpo vertebral dorsal inferior. Esófago levemente dilatado con contenido.

Impresión:
Densidades intralobulillares corticales de aspecto intersticial, inespecíficas. Pequeños nódulos pulmonares de naturaleza indeterminada. Se sugiere controlar.